Antecedentes clínicos: Síndrome febril en estudio. Se compara con tomografía de octubre de 2017.
Hallazgos: Tráquea y bronquios permeables. Atelectasia y cambios cicatriciales pleuropulmonares en las regiones apicales, mayor a izquierda, sin cambios al comparar con estudio anterior. Se ha resuelto en gran parte el foco de condensación que se observa en el lóbulo medio, persistiendo algunas opacidades peribronquiales en vidrio esmerilado, escasas. No se observa aparición de otros focos de condensación. Nódulos en el lóbulo inferior izquierdo el mayor de ellos de 7 mm, sin cambios. No se observa derrame pleural. Aorta torácica y arteria pulmonar de calibre conservado. Corazón de tamaño normal. No se observan adenopatías mediastínicas. Ganglio hiliar derecho aumentado de tamaño, sin cambios. Estructura ósea sin lesiones destructivas o infiltrativas. Esteatosis hepática difusa.
Impresión: Cambios cicatriciales apicales sin cambios. Resolución parcial de el compromiso infeccioso-inflamatorio de la lóbulo medio. Pequeños nódulos pulmonares sin cambios.